TC de tórax

Hallazgos:
En el lóbulo inferior derecho se identifica una masa de partes blandas de 86 x 48 x 10 cm, en sus diámetros transverso, anteroposterior y longitudinal respectivamente, homogénea, con pequeña calcificación en su espesor, que contacta con un conglomerado de adenopatías subcarinales, lobares e interlobares derechas, englobando y comprimiendo parcialmente el bronquio intermedio. Además se identifican adenopatías paratraqueal derecha (31 mm) y supraclavicular derecha (27 mm). Dos nódulos sólidos de 7 (imágenes 47 y 136) en el segmento apical del lóbulo superior izquierdo. Nódulo de 2 mm (imagen 86) en segmento lateral del lóbulo medio No se observan imágenes de condensación. Ateromatosis cálcica aortica y coronaria. Derrame pleural laminar derecho. Corazón de tamaño normal. Leve derrame pericardico. Grandes vasos mediastínicos de calibre y trayecto normales. Aterosclerosis aórtica y coronaria. Esqueleto torácico sin lesiones de aspecto agresivo.

Impresión:
Masa pulmonar derecha de aspecto neoplásico asociada a un conglomerado de adenopatías hiliares y mediastínicas. Derrame pleural laminar ipsilateral. Pequeños nódulos pulmonares de naturaleza indeterminada. Leve derrame pericardico.